Descripción de hallazgos: Examen técnicamente adecuado, con buena opacificación de la arteria pulmonar y sus ramas. No se observan defectos de llene en el árbol arterial pulmonar compatibles con trombos. Tronco de la arteria pulmonar de 26 mm de diámetro, normal. Cámaras cardiacas de tamaño conservado, con relación VD/VI < 1. Reflujo del medio de contraste hacia vena cava inferior y venas hepáticas. Aorta de calibre normal. No se observa adenopatías mediastínicas ni hiliares. Derrame pleural bilateral de moderada cuantía, con atelectasia pasiva de lóbulos inferiores. Leve derrame pericárdico. Árbol traqueo-bronquial principal permeable. No se aprecian imágenes de condensación ni nódulos sospechosos. Leve vidrio esmerilado bilateral. Esqueleto torácico sin lesiones traumáticas ni infiltrativas evidentes. Sonda enteral con extremo infradiafragmático. PICC-line derecho, con extremo insinuado en aurícula derecha.
Impresión: Examen sin evidencias de tromboembolismo pulmonar. Derrame pleural bilateral de moderada cuantía, con atelectasia pasiva de lóbulos inferiores. Leve derrame pericárdico. Leve vidrio esmerilado bilateral, inespecífico, probablemente en contexto de edema.